TC de tórax

Descripción de hallazgos:
Árbol traqueo-bronquial principal permeable. No se observa focos de condensación. Pequeñas opacidades nodulares mal definidas en vidrio esmerilado en segmento basal lateral de lóbulo inferior derecho, no mayores de 4 mm. Bandas parenquimatosas atelectásicas de aspecto cicatricial en lóbulo superior derecho, língula superior y segmento superior de lóbulo inferior izquierdo, asociadas a pequeñas bronquiectasias cilíndricas, algunas calcificaciones parenquimatosas bilaterales y pequeñas opacidades nodulares. Bronquiolitos en el segmento superior del lóbulo inferior derecho, en relación a las bronquiectasias. Corazón de tamaño normal. Pericardio fino, sin derrame. No se observa derame pleural. Grandes vasos mediastínicos de calibre y trayecto conservados. No se observa linfonodos mediastínicos mayores a 10 mm. Linfonodo paratraqueal inferior derecho calcificado. Tiroides con aumento de tamaño difuso.

Impresión diagnóstica:
Pequeñas opacidades nodulares pulmonares indeterminadas. Bronquiectasias y atelectasias de aspecto cicatricial. Bocio difuso.